Hallazgos: Tráquea y vías principales permeables. Pulmones hipo insuflados. Opacidades lineales bilaterales en ambas bases pulmonares hacia sus aspectos posteriores de aspecto secuelar o atelectásico. Engrosamiento pleural en ambos ápices pulmonares de aspecto secuelar en segmento lingular inferior se identifica pequeña imagen nodular de 2 mm de diámetro mayor. Nódulo subpleural de 3 mm en el segmento antero medial del lóbulo inferior izquierdo. Pequeño nódulo de 2 mm en el segmento posterior del lóbulo inferior derecho. Grandes vasos mediastínicos de aspecto conservado. Tronco de la arteria pulmonar en su límite superior. Aorta torácica de calibre normal, con algunas placas ateromatosas calcificadas parietales no obstructivas. Corazón aumentado de tamaño con prominencia del ventrículo izquierdo, sin derrame pericardico. Linfonodos mediastínicos de tamaño normal.
Impresión: Nódulos bilaterales de naturaleza indeterminada. Cardiomegalia. Ateromatosis aórtica.